TC DE TÓRAX

ANTECEDENTES CLÍNICOS:
Hernia hiatal gigante.

HALLAZGOS:
Tráquea y bronquios permeables, de calibre conservado. Parénquima pulmonar sin focos de condensación ni nódulos sospechosos. Bandas atelectásicas basales. No se observa derrame pleural. Aorta torácica y arteria pulmonar de calibre conservado. Placas de calcio en la pared aórtica y arterias coronarias. Corazón de tamaño normal. No se observan adenopatías hiliares o mediastínicas. El hiato esofágico se observa dilatado. Gran hernia hiatal con deslizamiento de la unión gastroesofágica y la mayor parte del estómago al tórax. Estructura ósea sin lesiones destructivas o infiltrativas. Quistes renales.

IMPRESIÓN:
Gran hernia hiatal. Aterosclerosis aórtica y coronaria.